Descripción de hallazgos: Catéter de drenaje multipropósito derecho con extremo distal subfrénico. Árbol tráqueo-bronquial principal permeable. Grandes vasos mediastínicos de trayecto y calibre normal, permeables. Derrame pleural derecho actualmente leve, persiste atelectasia parcial del lóbulo medio y lóbulo inferior. Se ha resuelto el derrame pleural izquierdo. Atelectasias subsegmentarias basales izquierdas. Se han resuelto las opacidades nodulares y en vidrio esmerilado del lóbulo superior derecho. Resto del estudio sin cambios.